Informe de TC de tórax
Hallazgos: Árbol traqueobronquial principal permeable. Mínimo enfisema centrolobulillar en ápice izquierdo. Nódulos sólidos de 6 mm en el segmento lateral del LM (imagen 87), de 8 mm y 6 mm en el segmento lateral de la língula (imagen 87 y 105), de 3 mm en el segmento basal lateral del LID (imagen 106), de 5 mm en el segmento superior del LII (imagen 93) y de 5 mm en el segmento basal lateral del LII (imagen 115). Superficies pleurlales y pericardio sin alteraciones. Corazón de tamaño normal. Grandes vasos mediastínicos de calibre y trayecto normales. No se observan linfonodos mediastínicos aumentados de tamaño. Esqueleto torácico sin lesiones traumáticas ni destructivas.
Impresión: Pequeños nódulos sólidos bilaterales de naturaleza indeterminada. Mínimo enfisema en ápice izquierdo.